Informe de TC de tórax
Hallazgos: Tráquea y bronquios principales permeables. Grandes vasos mediastínicos de trayecto y calibre normales. No se observa linfonodos mediastínicos aumentados de tamaño. Corazón de tamaño normal. No se observa nódulos pulmonares sospechosos. No se observa derrame pleural.
Impresión diagnóstica: Sin evidencias de diseminación intratorácica.